TC de tórax
Hallazgos: Artefacto por movimiento cardíaco. Adecuado contraste de la arteria pulmonar y sus ramas, no se observaron defectos de llenado que sugieran trombos. Tronco de la arteria pulmonar de calibre normal, mide 26 mm. Corazón de tamaño normal, no se observa derrame pericárdico. Aorta torácica permeable de calibre normal. Leve aumento de tamaño del lóbulo tiroideo izquierdo. No se observaron adenopatías. Muy pequeña hernia hiatal por deslizamiento. Ascenso de la cúpula frénica derecha. Vía aérea principal permeable. Ha aumentado el vidrio esmerilado periférico rodeando las condensaciones en los lóbulos superiores y lóbulo medio, mientras que hay discreta disminución de tamaño de las condensaciones de los lóbulos inferiores y del lóbulo superior derecho. Sin lesiones óseas de carácter agresivo. Disminución difusa de la densidad hepática, compatible con esteatosis.
Impresión: Sin evidencias de tromboembolismo pulmonar. Discreta disminución de tamaño de los focos de condensación y leve aumento del vidrio esmerilado, según lo descrito.